Tomografía computada de tórax
Descripción de hallazgos: Tráquea y bronquios principales permeables. Enfermedad pulmonar multifocal, con lesiones nodulares y focos de condensación lobulillares distribuidas difusamente asociadas a imágenes en árbol en brote adyacentes. Condensación en el lóbulo inferior izquierdo con imágenes nodulares hipodensas en su espesor. Moderado derrame pleural izquierdo asociado a engrosamientos nodulares. Derrame pleural laminar a derecha. Corazón aumentado de tamaño. Leve derrame pericárdico. Grandes vasos mediastínicos de calibre y trayecto normal. La aorta ascendente mide 32 mm y la descendente 26 mm con algunas placas ateromatosas calcificadas en el arco aórtico. El tronco de la arteria pulmonar mide 22 mm. Adenopatía subcarinal e hiliares izquierdas de centro hipodenso, de 15 y 10 mm de diámetro respectivamente. Linfonodos paratraqueales bilaterales, aortopulmonares, prevasculares menores de 10 mm de diámetro en el eje menor. En cortes abdominales se observa aerobilia, asociada a dilatación de la vía biliar extrahepática hasta 11 mm a nivel del hepático común y una lesión focal de aproximadamente 50 mm de diámetro en el segmento VII asociado a signos de hepatectomía parcial del lóbulo derecho. Dos lesiones de aspecto quístico en la cola del páncreas de 12 y 15 mm respectivamente. Adenopatía retroportal con centro necrótico. Lesión hipodensa de aspecto quístico en el polo superior del riñón izquierdo.
Impresión: Enfermedad pulmonar multifocal, posiblemente diseminación metastásica. Las imágenes en árbol en brote pueden traducir compromiso endovascular. Moderado derrame pleural izquierdo con imágenes nodulares sugerentes de metástasis. Cardiomegalia y leve derrame pericárdico. Lesión focal hepática. Lesiones pancreáticas de aspecto quístico. Aerobilia.